DESCRIPCIÓN DE HALLAZGOS:
El árbol tráqueo bronquial principal se observa permeable. Las estructuras vasculares mediastínicas no presentan alteraciones. Linfonodos en mediastino medio en situación paraaórtica, aorto pulmonares, para traqueales y subcarinales. No sobrepasan los 10 mm. de diámetro en el eje menor. Cámaras cardíacas de tamaño normal. No se observa derrame pleural. No se observa derrame pericárdico. No identifico nódulos pulmonares.